HALLAZGOS: Árbol tráqueo-bronquial principal permeable. Pulmones regularmente insuflados, sin nódulos. Múltiples focos de condensación periféricos comprometiendo de manera predominante los segmentos basales asociadas a bronquiolectasias. No se observa derrame pleural. Linfonodos mediastínicos de hasta 9 mm de diametro menor en localizaciones aortopulmonar, pretraqueal y perihiliar. Corazón de tamaño normal. Grandes vasos mediastínicos de trayecto y calibre normales.
IMPRESIÓN: Focos de condensacion perifericos de predominio basal, que pueden corresponder a neumonia organizada (COP) o menos probablemente neumonia eosinófila.